TC de tórax

Descripción de hallazgos:
Tráquea y bronquios principales permeables. Vasos mediastínicos de trayecto y calibre normal. No se observa condensación ni derrame pleural. Algunos pequeños nódulos pulmonares de hasta 3 mm en los segmentos posterior del lóbulo superior derecho (119), lateral del lóbulo medio (imagen 170), basal lateral del lóbulo inferior derecho (121) y basal posterior del LII (imagen 209). Atelectasia basal del lóbulo inferior izquierdo y língula, con leve elevación del hemidiafragma izquierdo. En el mediastino anterior prevascular se observa al menos cuatro linfonodos aumentados de tamaño, el mayor de 15 mm en el eje menor. No se observa otros linfonodos mediastínicos o hiliares aumentados de tamaño. Corazón de tamaño normal. No se observa derrame pericárdico. Lecho tiroideo con cambios post quirúrgicos. Esqueleto torácico sin lesiones traumáticas ni infiltrativas. Quistes parapiélicos renales izquierdos.

Impresión:
Adenopatías mediastínicas. Pequeños nódulos pulmonares bilaterales, de naturaleza indeterminada.